INFORME DE TC DE TÓRAX
DESCRIPCIÓN DE HALLAZGOS: Árbol traqueo-bronquial principal permeable, con engrosamiento de las paredes bronquiales. Se observan focos de condensación en el segmento basal posterior izquierdo, en el basal posterior derecho y en el lóbulo medio, en su segmento medial.Algunos focos de atenuación en vidrio esmerilado en segmentos posterior del lóbulo superior derecho y anterior del lóbulo superior izquierdo, principalmente. Superficies pleurales y pericardio sin alteraciones. Corazón de tamaño normal. Grandes vasos mediastínicos de trayecto y diámetro normales. Placas calcificadas aórticas, coronarias y en troncos supraaórticos. No se observan linfonodos mediastínicos aumentados de tamaño. Fracturas en el 10, 11 y 12 arco costal posterior derecho de aspecto antiguo.
IMPRESIÓN: Los hallazgos descritos en el parénquima pulmonar son inespecíficos, podría corresponder a etiología inflamatoria-infecciosa. Ateromatosis cálcica.